INFORME DE TC DE TÓRAX

DESCRIPCIÓN DE HALLAZGOS:
Artefacto de movimiento respiratorio, limita la visualización de las bases. Tráquea y bronquios principales permeables. Leve engrosamiento parietal bronquial difuso. No se observan focos de condensación ni nódulos de carácter sospechoso. Quiste pulmonar de pared fina de 7 mm del segmento apical del lóbulo superior derecho. Atelectasias de las zonas dependientes posteriores de los lóbulos inferiores. Superficies pleurales sin alteraciones. Corazón de tamaño normal. Pericardio con escasa cantidad de líquido. Grandes vasos mediastínicos de calibre y trayecto normal. Placas de ateroma extensa calcificadas y no calcificadas aórticas, de troncos supraaórticos, coronarias y calcificaciones del plano valvular aórtico, en aorta, algunas de superficie irregular. Linfonodos paratraqueal superior derecho y diafragmático anterior derecho de 8 mm. Aumento difuso de tamaño de la glándula tiroides. Fracturas con signos de consolidación de arcos costales anteriores derechos.

IMPRESIÓN:
Ateromatosis aortocoronaria. Bocio difuso.